Informe de TC de tórax
Hallazgos: Opacidades parenquimatosas en vidrio esmerilado, difusas y bilaterales, de predominio periférico más acentuados a derecha. Estas áreas presentan engrosamiento septal dando el aspecto de empedrado. Nódulos poligonales pericisurales de 4 mm en el lóbulo medio, segmento apicoposterior del LSI y basal izquierdo compatibles con linfonodos. También se identifican otros nódulos de 4 mm, dos en el segmento anterior del LSD derecho, uno en la língula y segmento basal lateral de LII de similar naturaleza. Superficies pleurales y pericardio sin alteraciones. Corazón de tamaño normal. Grandes vasos mediastínicos de trayecto y calibre normales. No se observan linfonodos mediastínicos aumentado de tamaño. Esqueleto torácico sin lesiones de aspecto agresivo.
Impresión: Compatible con neumonía con patrón típico para COVID-19.